Tomografía computada de tórax
Descripción de hallazgos: Árbol traqueo bronquial principal permeable. Focos de condensación comprometiendo lóbulo inferior izquierdo y la región central del lóbulo superior izquierdo, asociado a pequeños focos de relleno alveolar y en vidrio esmerilado en lóbulo superior derecho. Condensación atelectásica de lóbulo inferior derecho. En la cavidad pleural izquierda se observa una colección residual escasa, que contiene líquido y algunas burbujas de gas y alcanza un espesor de 5 a 6 mm. Hay un drenaje dirigido hacia la región del hipocondrio izquierdo. Hay leve enfisema de las partes blandas de la pared torácica izquierda. Derrame pericárdico leve. A derecha no se observa derrame pleural. Vía venosa por vía subclavia izquierda con extremo distal en vena cava superior.
Impresión: Control de empiema pleural drenado, reexpansión parcial del campo pulmonar izquierdo. Mínima colección hidroaérea residual en cavidad pleural izquierda.